Tomografía computada de tórax
Hallazgos: Se logra adecuada opacificación de grandes vasos mediastínicos. Defecto de llene sugerente de trombo en rama segmento basal lateral del lobulo inferior derecho Árbol tráqueo bronquial principal permeable. Atelectasia plana en segmento medial del lóbulo medio derecho, asociado a un nódulo sólido de 1,7 cm de diámetro mayor. No se observa derrame pleural. Corazón de tamaño normal. No se observan derrame pericárdico. No se observan linfonodos mediastínicos mayores a 10 mm. Se observan 3 nódulos sólidos de la pared toracica, dos en relación a la mama derecha de 1 cm de diametro y el mayor de 16 mm en la mama izquierda. En situación paramediana derecha por dorsal se observa una masa sólida con densidad de partes blandas que impresiona originarse en el tejido celular subcutáneo que mide 8,5 x 4 x 9 cm, no impresiona comprometer planos profundos. Inmediatamente craneal a esta masa se observa un nódulo subcutaneo de 1,5 cm.
Impresión: TEP Nódulo pulmonar. Masa sólida dorsal paramediana derecha. Nódulos de la pared toracica.